TC de tórax

Descripción de hallazgos:
Árbol traqueo-bronquial principal permeable. Se mantiene sin variación el nódulo sólido de 5 mm en el segmento basal lateral del lóbulo inferior izquierdo (263), al igual que los pequeños nódulos menores de 2 mm en los segmentos anterior del LSI (imagen 115) y basal posterior del LII (imagen 256). No han aparecido nuevos nódulos ni focos de condensación. Superficies pleurales y pericardio sin alteraciones. Corazón de tamaño normal. Grandes vasos mediastínicos permeables y de calibre conservado. No se observan linfonodos mediastínicos aumentados de tamaño. Tampoco se identifican lesiones óseas de aspecto agresivo.

Impresión:
Pequeños nódulos pulmonares izquierdos estables desde el 2015.